TC de tórax

Descripción de hallazgos:
Árboll traqueo-bronquial principal permeable. Algunos focos de impactación mucosa. No se identifica foco de condensación ni nódulos mayores de 3 mm. No se identifica derrame pleural ni pericárdico. Grandes vasos mediastínicos de trayecto y calibre normales, con algunas placas ateromatosas aórticas. Arteria subclavia derecha aberrante como variante. Corazón de tamaño normal, con algunas calcificaciones coronarias. No se identifican adenopatías mediastínicas ni hiliares. En estudio torácico no muestra lesiones traumáticas ni destructivas.

Impresión:
Examen sin hallazgos sugerentes de diseminación en el tórax.